Descripción de hallazgos: Persiste un nódulo en forma triangular ubicado en la língula, sin variación significativa. Persisten signos de enfermedad pulmonar intersticial caracterizado por patrón difuso reticular de predominio periférico. Se ha hecho evidente una adenopatía de 12 mm a nivel del hilio pulmonar izquierdo, justo por encima de la vena pulmonar inferior izquierda, en el examen previo correspondía a un linfonodo de tamaño normal. No observo otras alteraciones mediastínicas. La aorta persiste con una dilatación leve de su porción ascendente hasta 4,5 cm, presenta placas ateromatosas parietales mixtas. Corazón de tamaño normal. No hay alteraciones pericárdicas.
Impresión: Control de Ca de vejiga, nódulo pulmonar de pequeño tamaño que ha permanecido estable. Enfermedad pulmonar intersticial, estable. Aumento de tamaño de linfonodo del hilio pulmonar izquierdo, hallazgo inespecífico.